Hallazgos: Artefacto de movimiento respiratorio. Examen técnicamente adecuado, con buena opacificación de la arteria pulmonar y sus ramas. Defecto de llene de aspecto reciente en la arteria interlobar izquierda, inmediatamente posterior a la emergencia de la rama para el segmento superior del lóbulo inferior, y de la rama para el segmento apical del lóbulo superior derecho. No hay signos de sobrecarga ventricular ni de infarto pulmonar. Vía aérea principal permeable. Focos de vidrio esmerilado y de relleno alveolar bilaterales, algunos redondeados, que comprometen todos nódulos pulmonares, de distribución predominantemente periférica. Derrame pleural bilateral, leve a izquierda y laminar a derecha. Corazón de tamaño normal, con relación VD/VI < 1. No se observa derrame pericárdico. Ateromatosis coronaria. Grandes vasos mediastínicos de calibre normal. El tronco de la arteria pulmonar mide 22 mm. Ateromatosis aórtica y de vasos supraaórticos. Adenopatía paratraqueal inferior derecha de 10 mm. No se identifican lesiones óseas de características agresivas.
Impresión diagnóstica: Tromboembolismo pulmonar de aspecto reciente en la arteria interlobar izquierda, , y de la rama para el segmento apical del lóbulo superior derechosin signos de sobrecarga ventricular ni infarto pulmonar. Compromiso pulmonar bilateral, con patrón altamente sugerente de COVID-19. Leve derrame pleural bilateral, mayor a izquierda. Adenopatía mediastínica. Ateromatosis aortocoronaria y de vasos supraaórticos.